Tomografía computada de tórax

Hallazgos:
Árbol traqueo-bronquial principal permeable. Escasos nódulos centrolobulillares en los ápices pulmonares, sin cambios. Pequeños nódulos sólidos, el mayor de ellos triangular de 4 mm el segmento basal posterior del LII (imagen 195), sin variaciones. El resto de los pequeños nódulos de hasta 3 mm, algunos de menor densidad, ubicados en el segmento apical y anterior del LSD (imágenes 89 y 96 respectivamente), en el segmento superior del LID (imagen 141) y en el segmento apicoposterior del lóbulo superior izquierdo (imagen 66), tampoco muestran cambios. No han aparecido nuevos nódulos pulmonares. Tenue retículo subpleural asociado a engrosamiento septal en el segmento anterior del LSD y en el segmento lateral del lóbulo medio, de aspecto post-actínico. Mínimo enfisema centrolobulillar. Superficies pleurales y pericardio sin alteraciones. Corazón de tamaño normal. Grandes vasos mediastínicos de trayecto y calibre normales. No se observan linfonodos mediastínicos, axilares ni en cadenas mamarias internas aumentados de tamaño. Esqueleto torácico sin lesiones traumáticas ni infiltrativas evidentes. Lesión esclerótica en un cuerpo vertebral dorsal bajo sin cambios, posiblemente corresponda a un foco de enostosis dado su densidad mayor a 1200 UH. Nódulos mamarios bilaterales, sin cambios. Resto sin cambios.

Impresión:
Pequeños nódulos pulmonares estables. Cambios post-actínicos pulmonares a derecha. Enfisema pulmonar.